TOMOGRAFÍA COMPUTADA DE TÓRAX

HALLAZGOS:
Persisten los trombos en arteria lobar superior derecha, en la rama común para los lóbulos medio e inferior, en la rama lobar inferior del pulmón derecho y en la rama segmentaria para el segmento basal posterior izquierdo. Calibre del tronco de la arteria pulmonar alcanza 22mm, sin cambios. La relación entre el diámetro del ventrículo derecho y el ventrículo izquierdo es menor a 1.No se observa derrame pericárdico ni derrame pleural.Árbol traqueo bronquial principal permeable. Ha aparecido sendos focos de condensación bibasales, de aspecto heterogéneo, con algunas bandas atelectásicas adyacentes, sugerentes de infartos pulmonares. No se observa derrame pleural. Resto del examen sin cambios.

IMPRESIÓN:
Condensaciones bibasales sugerentes de infartos pulmonares.